TOMOGRAFÍA COMPUTADA DE TÓRAX
DESCRIPCIÓN DE HALLAZGOS: Árbol traqueo-bronquial principal permeable. No se observan imágenes de condensación ni nódulos sospechosos. Signos de enfermedad intersticial difusa conocida, caracterizada por retículo y panal periférico de predominio basal, con clara gradiente ápico-basal, asociada a bronquiectasias por tracción y escaso vidrio esmerilado en las bases, sin cambios significativos respecto estudio previo. Superficies pleurales y pericardio sin alteraciones. Grandes vasos mediastínicos de calibre trayecto normales. Tronco de la arteria pulmonar levemente dilatada, mide 32 mm, al igual que en estudio previo. Algunas placas ateromatosas calcificadas aórtico y de los vasos supraaórticos. Corazón de tamaño normal. Linfonodo paratraqueal inferior derecha de 13 mm, sin cambios significativos. Imagen densa alargada hasta 49 mm en reconstrucción, de ubicación subaórtica y respecto no agresivo, que en estudio previo medía 46 mm, que podría corresponder a linfonodo. No se observan lesiones óseas traumáticas ni destructivas.
IMPRESIÓN: Enfermedad pulmonar intersticial con patrón neumonía intersticial usual, sin cambios respecto estudio previo. Leve dilatación de la arteria pulmonar, sin cambios.